TC de tórax
Hallazgos: Artefacto por movimiento respiratorio, que disminuye la calidad de imagen. Vía aérea principal permeable. Focos de condensación parcheados peribroncovasculares y periféricos en el lóbulo superior derecho, lóbulo superior izquierdo y, con mayor compromiso, en los lóbulos inferiores. Derrame pleural leve a moderado a derecha con componente intracisural y laminar izquierdo. Trazas de enfisema centrolobulillar. Aumento de calibre del tronco de la arteria pulmonar, mide 32 mm. Calcificaciones parietales aórticas y en el origen de los troncos supraaórticos. Corazón de tamaño conservado. Calcificaciones en arterias coronarias. No se observa derrame pericárdico. Linfonodos mediastínicos de tamaño conservado, varios calcificados. Cambios degenerativos glenohumerales bilaterales. Sin lesiones óseas de carácter agresivo.
Impresión diagnóstica: Hallazgos compatibles con neumonía multifocal. Derrame pleural bilateral mayor a derecha. Ateromatosis aortocoronaria. Dilatación de la arteria pulmonar.